HALLAZGOS:
Aorta torácica con leve dilatación de la región sinusal. Medidas de la aorta: Segmento Medida (mm) Anillo valvular aórtico 35 x 28 Porción sinusal 44 Unión sino-tubular 34 Aorta ascendente 40 Aorta ascendente distal 38 Arco aórtico transverso 31 Descendente 30 Algunas calcificaciones en el arco aórtico, válvula aórtica y aorta descendente. Troncos supraaórticos permeables y calibre normales. En la aorta ascendente no se observan placas de calcio. Válvula aórtica tricúspide con signos de insuficiencia. El nacimiento de las arterias coronarias es normal. Tronco izquierdo corto, mide menos de 4 mm Tronco de la arteria pulmonar de 24 mm de diámetro. Corazón aumentado de tamaño, a expensas del VI, el cual mide de 54 mm en la diástole. Grosor ventricular izquierdo aumentado, mide 15 mm en el septo. Fracción de eyección 66%. Linfonodos mediastínicos de tamaño normal. Superficies pleurales y pericardio sin alteraciones. Árbol traqueo-bronquial principal permeable. Moderado enfisema centrolobulillar y paraseptal. Algunos nódulos pulmonares sólidos, el mayor de 3 mm ubicado en el lóbulo medio (imagen 187). No se observan imágenes de condensación. Atelectasia lineal basal derecha. Esqueleto torácico sin lesiones. Calcificación en el lóbulo tiroideo izquierdo.

IMPRESIÓN:
Valvulopatía aórtica con signos de insuficiencia. Dilatación de la raíz aórtica. Tronco coronario izquierdo corto. Dilatación e hipertrofia ventricular izquierda Ateromatosis aórtica leve. Enfisema pulmonar.